TC DE TÓRAX
HALLAZGOS: Árbol traqueo bronquial principal permeable, con algunas secreciones en el lumen de la tráquea. Mínimo engrosamiento septal bilateral. Tenues opacidades reticulares periféricas pulmonares bilaterales, algo mayores a derecha, inespecíficas. Derrame pleural bilateral previa. Atelectasia basal posterior derecha. Atelectasia y condensación de gran parte del LII. Derrame pericárdico moderado - severo, que mide hasta 30 mm de grosor, con algunas áreas de mayor densidad principalmente adyacente a la aurícula derecha, de aspecto hemático. Catéter de drenaje pericárdico con extremo distal en la región posterior, adyacente al tercio medio del VI. Corazón de tamaño aumentado, con calcificaciones parietales de arterias coronarias y válvula aórtica. Leve dilatación de aorta ascendente, que mide hasta 43 mm. Ateromas aórticos calcificados marginales. Arteria pulmonar dilatada, mide 37 mm. No se observan adenopatías mediastínicas. No se identifica lesiones óseas destructivas en el esqueleto torácico.
IMPRESIÓN: Derrame pericárdico moderado - severo. Derrame pleural bilateral leve. Dilatación de la arteria pulmonar, sugerente de hipertensión pulmonar. Dilatación de aorta ascendente. Ateromatosis aórtica y de arterias coronarias. Cardiomegalia.